TC de tórax
Hallazgos: Árbol traqueo-bronquial principal permeable. No se observa focos de condensación. Pequeño nódulo calcificado en el lóbulo medio, conocido. No han aparecido nuevos nódulos sospechosos. No se observa derrame pleural. Superficies pleurales y pericárdica sin alteraciones. Corazón de tamaño normal. Grandes vasos mediastínicos de trayecto y calibre conservados. No se observan adenopatías mediastínicas. Cambios degenerativos dorsales. No se observan lesiones óseas destructivas.
Impresión: Examen sin evidencia de diseminación torácica.